Hallazgos:
Arbol tráqueo bronquial principal permeable. En el parénquima pulmonar no se reconoce nódulos ni áreas de condensación. No hay derrames pleural ni pericárdico. Corazón y grandes vasos de calibre y trayecto normal, no hay adenopatías mediastínicas.

Impresión:
Sin evidencias de diseminación torácica de primario conocido.